TOMOGRAFÍA COMPUTADA DE TÓRAX
DESCRIPCIÓN DE HALLAZGOS: Tráquea y bronquios principales dilatado, permeables. Foco de condensación basal posterior del lóbulo inferior derecho, asociado a bronquiectasias con contenido de densidad líquida. Pequeños focos de vidrio esmerilado en el segmento apicoposterior del lóbulo superior izquierdo y língula. Imágenes de árbol en brote en el segmento posterior del lóbulo superior derecho. Superficies pleurales y pericardio sin alteraciones. Corazón de tamaño normal. Ateromatosis coronaria. Grandes vasos mediastínicos de trayecto y calibre normales. No se observa linfonodos mediastínicos aumentados de tamaño. No se aprecia lesiones óseas traumáticas ni destructivas.
IMPRESIÓN: Foco de condensación basal posterior derecha que puede estar en contexto de neumonía aspirativa. Dilatación del árbol traqueo-bronquial principal. Bronquiectasias. Focos de vidrio esmerilado y de árbol en brote de origen inflamatorio - Infeccioso. Ateromatosis coronaria.